TC de tórax

Hallazgos:
Árbol tráqueo bronquial principal permeable. Tenue enfisema centrolobulillar en la regiones superiores. Sin imágenes de condensación. Pequeños nódulos pulmonares, no mayores de 3 mm, el más evidente de ellos en la língula (imagen 91). Superficies pleurales y pericardio sin alteraciones. Corazón de tamaño normal. Aorta de calibre normal y con calcificaciones parietales. Arteria pulmonar de calibre conservado. Calcificaciones en arterias coronarias. No se observa linfonodos mediastínicos aumentados de tamaño. Linfonodos retrocrurales levemente aumentados de tamaño, de hasta 8 mm. Tiroides de aspecto normal. Esqueleto torácico sin lesiones traumáticas ni infiltrativas evidentes. En abdomen se observa masa renal izquierda de aproximadamente de 93 mm en el eje axial. Lesión focal de la cola de páncreas de 29 mm y esplénica de 26 mm.

Impresión diagnóstica:
Leve enfisema pulmonar. Pequeños nódulos pulmonares de naturaleza indeterminada, Masa renal izquierda. Lesión focal de la cola de páncreas y esplénica. Adenopatías retrocrurales.